Informe de TC de tórax
Hallazgos: Se logra adecuada opacificación de arteria pulmonar y ramas principales no identificando defecto de llene en ninguno de sus segmentos. Tronco arteria pulmonarÑ 2.9 cm aprox. Camaras cardiacas de tamaño normal. Relacion VI VD menor a 1. En parénquima pulmonar destacan bandas lineales en segmentos apicales de lóbulos superiores y segmentos superiores de lóbulos inferiores, sugerentes de bandas cicatriciales. Además, se observan opacidades en vidrio esmerilado asociado a algunas condensaciones centrolobulillares, de predominio en lóbulos superiores. Nódulo sólido subpleural en segmento lateral del LMD de 6mm aprox. No se observan linfonodos mediastínicos aumentados de tamaño. Corazón de tamaño conservado. Tráquea y bronquios fuentes permeables. Grandes vasos de calibre y trayecto conservado.
Impresión: Examen sin evidencias de tromboembolismo pulmonar. Los hallazgos descritos a nivel pulmonar, que por los antecedentes clínicos podría corresponder a hemorragia alveolar o estar en relación a toxicidad a drogas.